TC DE TÓRAX
DESCRIPCIÓN DE HALLAZGOS: Árbol tráqueo-bronquial principal permeable. Bronquio traqueal para el lóbulo superior derecho como variante anatómica. Divertículos traqueales. No se observa imágenes de condensación ni nódulos. Pleura sin alteraciones. Corazón de tamaño normal. Pericardio sin alteraciones. Grandes vasos mediastínicos de trayecto y calibre normal. Vena cava izquierda persistente independiente (sin vena braquiocefálica izquierda). No se observa linfonodos mediastínicos aumentados de tamaño. Esófago dilatado en su segmento proximal, lateralizado a derecha y con contenido líquido. Esqueleto óseo sin lesiones destructivas. Fusión parcial posterior de 4ta y 5ta costilla derechas.
IMPRESIÓN DIAGNÓSTICA: Examen sin evidencia de diseminación.